HALLAZGOS:
Árbol traqueo-bronquial principal permeable. Pulmones adecuadamente insuflados, sin imágenes de condensación. Nódulo de 5 mm el lóbulo superior izquierdo (imagen 38). Escasas imágenes de enfisema. Superficies pleurales y pericardio sin alteraciones. Disección de la aorta descendete entre T9 y L1, en una extension longitudinal de 107 mm, con orificio enteral visible en la región distal. El diámetro mayor transverso es de 46 mm y un lumen verdadero efectivo de 32 mm. Algunas ramas dorsales intercostales no se ven lumen falso. No se observan ramas viscerales depedientes del lumen falso. Algunas placas ateromatosas calciicadas aórticas. Corazón aumentado de tamaño, con hipertrofia concéntrica del ventrículo izquierdo. Grandes vasos mediastínicos de trayecto y calibre normales. No se observan linfonodos mediastínicos aumentados de tamaño. Esqueleto torácico sin lesiones traumáticas ni infiltrativas evidentes.

IMPRESIÓN:
Disección aórtica limitada a la aorta descendente y proximal de aorta abdominal, sin signos de complicación. Cardiomegalia e hipertrofia concentrica del ventrículo izquierdo. Leve enfisema. Pequeño nódulo pulmonar superior izquierdo inespecífico.